Descripción de hallazgos: Vía aérea principal permeable. No se observa focos de condensación ni nódulos pulmonares de carácter sospechoso. Vidrio esmerilado parcheado de predominio peribroncovascular, compromete todos los lóbulos pulmonares, con predominio en las regiones medio - superiores y a derecha; en los lóbulos inferiores es más tenue y difuso. No se observa derrame pleural ni neumotórax. Grandes vasos mediastínicos de calibre conservado. Calcificaciones parietales aórticas. Corazón de tamaño normal, no se observa derrame pericárdico. Calcificaciones en arterias coronarias. Sin lesiones óseas de carácter agresivo. No se observaron adenopatías mediastínicas. Disminución difusa de la densidad hepática. Calcificaciones puntiformes en los senos renales.
Impresión diagnóstica: Vidrio esmerilado multifocal bilateral, con patrón inespecífico para Covid 19, por lo que se debe considerar éste y otros diagnósticos diferenciales. Ateromatosis aortocoronaria. Esteatosis hepática difusa. Microlitiasis renal bilateral.